TC de tórax

Descripción de hallazgos:
Vía aérea principal permeable. Estabilidad en tamaño y número de los nódulos pulmonares bilaterales; los de mayor tamaño miden 5 mm y se ubican en la língula (imagen 133) y en el segmento basal anterior del lóbulo inferior derecho (imagen 188). Cambios fibróticos post actínicos en las regiones mediales de ambos pulmones, sin variaciones. No se observa aparición de focos de condensación. No se identifica derrame pleural ni pericárdico. Corazón de tamaño normal. Grandes vasos mediastínicos de calibre normal. No se observan adenopatías. No se identifican lesiones óseas de aspecto agresivo. Tiroides aumentada de tamaño, de similar magnitud. Reservorio de quimioterapia en región pectoral derecha con extremo de su catéter en vena cava superior, sin cambios. Tejido con densidad partes blandas del mediastino anterior, sin variaciones.

Impresión:
Estabilidad en tamaño y número de los nódulos pulmonares bilaterales. Resto del estudio sin variaciones.